Informe de TC de tórax

Hallazgos:
Arbol tráqueo bronquial principal permeable. Pulmones adecuadamente insuflados, sin imágenes de condensación ni nodulos. Superficies pleurales y pericardio sin alteraciones. Corazón de tamaño normal. Aorta ascendente mide 4 cm. Ateroma leve del arco aortico. Arteria pulmonar de trayecto y calibre normales. No se observan linfonodos mediastínicos aumentados de tamaño. Esqueleto torácico sin lesiones.

Impresión diagnóstica:
Discreta ectasia de aorta ascendente y ateroma del arco.